Informe de TC de tórax

Descripción de hallazgos:
Árbol tráqueo-bronquial principal permeable. Grandes vasos mediastínicos de trayecto y calibre normal. Pulmones bien insuflados, sin sombras de condensación. Pequeños nódulos pulmonares calcificados. Nódulo de 3 mm en el segmento medial del lóbulo medio y otro paracisural de 3 mm en el segmento anterior del lobulo superior derecho. No se observa derrame pleural. No se observa linfonodos mediastínicos aumentados de tamaño. Corazón de tamaño normal. Aorta con calcificacion parietal

Impresión:
Pequeños nódulos pulmonares de naturaleza indeterminada. Pequeños nódulos pulmonares calcificados de aspecto benigno.